TC de tórax
Hallazgos: Tráquea y bronquios principales permeables. Múltiples nódulos y masas pulmonares bilaterales, la mayor ubicada en disposición peribroncovascular central en el lóbulo superior derecho que actualmente mide 44 x 50 mm y previamente 63 x 60 mm. Presenta densidad heterogénea, es infiltrativa y se extiende hacia el mediastino infiltrando la vena pulmonar superior derecha y ocupando aproximadamente 50% de la cavidad de la aurícula izquierda, lo que representa menor extensión respecto a estudio previo donde el tumor llegaba al tercio medio del VI. Los otros nódulos también se han reducido de tamaño, a modo de ejemplo un nódulo en el segmento medial del lóbulo medio de 23 x 21 mm que presenta cavitación central, previamente medía 36 x 35 mm (imagen 137) y otro nódulo en el segmento posterior del lóbulo superior derecho mide 21 x 20 mm y previamente 40 x 32 mm. (Imagen 92). Nódulo del segmento anteromedial del lóbulo inferior izquierdo mide 12 x 7 mm y previamente 16 x 10 mm. (Imagen 179). Se han resuelto los focos de condensación y en vidrio esmerilado del campo pulmonar izquierdo. Derrame pleural leve a moderado derecho con densidad líquida, sin cambios respecto a estudio previo. No se observa derrame pericárdico. Corazón de tamaño normal. No se observan linfonodos mediastínicos aumentados de tamaño. Grandes vasos mediastínicos de calibre y tamaño normal. Esqueleto torácico sin lesiones. Cambios degenerativos en columna dorsal.
Impresión diagnóstica: Nódulos y masas pulmonares de menor tamaño respecto a estudio previo. Masa tumoral intraauricular izquierda, de menor tamaño respecto a estudio previo. Derrame pleural derecho, estable.